TOMOGRAFÍA COMPUTADA DE TÓRAX

HALLAZGOS:
Árbol tráqueo-bronquial principal permeable. Grandes vasos mediastínicos de trayecto y calibre normal. Pulmones bien insuflados, sin imágenes de condensación. Persiste sin cambios nódulo sólido en segmento apical del lóbulo superior derecho. El nódulo sólido del segmento basal lateral del lóbulo inferior izquierdo presenta un leve aumento de tamaño, actualmente 5,5 mm (mide 4 mm en examen previo). No se observan nódulos de reciente aparición. No se observa derrame pleural. No se observa linfonodos mediastínicos aumentados de tamaño. Corazón de tamaño normal.

IMPRESIÓN DIAGNÓSTICA:
Leve aumento de tamaño de nódulo sólido en lóbulo inferior izquierdo respecto a examen previo. Resto del examen sin cambios significativos.